TC de tórax
Descripción de hallazgos: Árbol traqueo-bronquial principal permeable. Escasas secreciones mucosas en bronquio fuente derecho. Pulmones sin imágenes de condensación ni nódulos sospechosos. Pequeños granulomas calcificados en el lóbulo superior derecho. Superficies pleurales y pericardio sin alteraciones. Corazón de tamaño normal. Grandes vasos mediastínicos de trayecto y calibre normales. No se observan linfonodos mediastínicos aumentados de tamaño. Esqueleto torácico sin lesiones traumáticas. El cuerpo vertebral de T12 presenta un área de alta densidad de bordes bien definidos, que puede corresponder a islote de condensación.
Impresión diagnóstica: Examen sin hallazgos significativos.